Informe de TC de tórax
Descripción de hallazgos: Se obtuvo buena representación del tronco de la arteria pulmonar y sus ramas principales. No se observan defectos de llenado sugerentes de trombos. El calibre del tronco de la arteria pulmonar alcanza 2.8 cm. La relación entre el diámetro del ventrículo derecho y el ventrículo izquierdo es menor a 1. No se observa derrame pericárdico. Opacidades en ambos segmentos basales posteriores de aspecto atelectásico asociado a dilatación bronquial, que estaban presentes en examen de enero 2012 No se observa derrame pleural ni signos de neumotórax. Leves signos de enfisema pulmonar bilateral mayor en lóbulos superiores y a izquierda. El calibre de las arterias bronquiales se encuentra dentro de límites normales. Persiste imagen de trombosis en la vena yugular derecha que no se ha extendido. Se ha retirado el reservorio de quimioterapia y actualmente se visualiza una colección en la pared de 21 x 16 mm
Impresión diagnóstica: Condensaciones atelectásicas bibasales. Leve enfisema pulmonar. Trombosis yugular derecha. Colección de pared torácica anterior derecha.